Informe de TC de tórax
Descripción de hallazgos: Árbol traqueo-bronquial principal permeable. Pulmones sin imágenes de condensación. Nódulos sólidos bilaterales (al menos 7) de entre 3 y 12 mm, de distribución al azar en ambos pulmones. Los de mayor tamaño se ubican en el segmento anterior del LSD y en el segmento basal posterior del LII (imágenes 98 y 261) de 12 y 11 mm respectivamente. Superficies pleurales y pericárdica sin alteraciones. Corazón de tamaño normal. Grandes vasos mediastínicos de trayecto y calibre normales. No se observa linfonodos mediastínicos aumentados de tamaño. Pequeño linfonodo pericárdico de 5 mm. Esqueleto torácico sin lesiones traumáticas ni infiltrativas evidentes.
Impresión: Nódulos pulmonares bilaterales compatibles con metástasis.